Descripción de hallazgos: Árbol traqueo-bronquial principal permeable. Pulmones sin imágenes de condensación. Dos pequeños nódulos del segmento anteromedial del LII de 3 mm (Imagen 243 y 217), descritos en examen anterior de 4 y 6 mm. No han aparecido nuevos nódulos pulmonares. Finas atelectasias subsegmentarias bibasales. Superficies pleurales y pericardio sin alteraciones. Grandes vasos mediastínicos de trayecto y calibre normales. Corazón de tamaño normal. No se observan linfonodos mediastínicos aumentados de tamaño ni la adenopatía supraclavicular izquierda descrita en el examen previo. Linfonodo parcialmente calcificado cervical bajo, en relación a la escotadura esternal, de significativo menor tamaño respecto estudio previo, mide 8 mm (antes 15 mm). Esqueleto torácico sin lesiones infiltrativas evidentes. Secuela de fracturas antiguas entre los 4º a 8º arcos izquierdos.
Impresión diagnóstica: Pequeños nódulos pulmonares, inespecíficos, de menor tamaño que en examen anterior. Estudio sin evidencias de diseminación torácica de primario conocido. Secuelas de fracturas costales izquierdas.